TC DE TÓRAX
DESCRIPCIÓN DE HALLAZGOS: Examen limitado por ausencia de uso de medio de contraste. Traquea y bronquios principales permeables. No se observa condensación ni nódulos. Atelectasia del segmento inferior de la língula. El parénquima pulmonar es de densidad conservada, homogénea. Corazón aumentado de tamaño. Pericardio sin alteraciones. Calcificaciones coronarias. Dilatación de la aorta ascendente y descendente, miden 46 y 34 mm. respectivamente. El tronco de la arteria pulmonar mide 29 mm. Placas de ateroma calcificadas en aorta y ramas supraaórticas y arterias coronarias. Adenopatías cervicales y paratraqueales inferiores derechas, que miden hasta 10 mm. Esqueleto torácico sin lesiones destructivas.
IMPRESIÓN DIAGNÓSTICA: Atelectasia del segmento inferior de la língula y segmento basal superior izquierdo. Leve aumento de tamaño de cadidades cardiacas Dilatación de aorta ascendente y descendente. Ateroesclerosis aortocoronaria.